Informe de TC de tórax

Descripción de hallazgos:
Vía aérea principal permeable. Pulmones adecuadamente insuflados. No se identifican imágenes de condensación ni nódulos sospechosos. Superficies pleurales sin alteraciones. Corazón de tamaño normal. Pericardio sin alteraciones. Grandes vasos mediastínicos de calibre y trayecto conservados. El tronco de la arteria pulmonar mide 23 mm de diámetro. No se identifica linfonodos mediastínicos mayores de 10 mm. Esqueleto torácico sin lesiones agresivas.

Impresión:
Examen sin evidencia de implantes secundarios de primario conocido.